TC de tórax

Descripción de hallazgos:
Artefacto de movimiento que limita la parcialmente interpretación de las imágenes. Arbol tráqueo bronquial principal permeable. Engrosamiento septal y áreas de retículo intralobulillar, asociado a bronquiectasias y bronquiolectasias por tracción de distribución peribroncovascular de predominio en lóbulo medio y língula, sin panal ni gradiente, que no muestran variaciones significativas respecto a estudio previo. Disminución significativa de las opacidades en vidrio esmerilado, principalmente en el segmento apical del LSD. Ha aparecido una opacidad de relleno alveolar con vidrio esmerilado periférico en el segmento basal lateral del LID. Enfisema paraseptal y centrolobulillar de predominio en lóbulos superiores, sin cambios. No se observan focos de condensación. Cambios postquirúrgicos del lóbulo superior derecho y lóbulo medio. No se observa derrame pleural. Derrame pericárdico laminar. Corazón de tamaño normal. Grandes vasos mediastínicos de trayecto y calibre normales. Adenopatías hiliares bilaterales sin cambios significativos respecto a estudio previo. Esqueleto torácico sin lesiones traumáticas ni destructivas. Pequeño nódulo tiroideo derecho, sin cambios. Engrosamiento parietal del fondo vesicular, sugerentes de adenomiomatosis.

Impresión diagnóstica:
Enfermedad intersticial difusa con fibrosis, con patrón inconsistente con UIP, con significativa disminución del vidrio esmerilado bilateral respecto al examen previo. Aparición de foco de relleno alveolar y vidrio esmerilado periférico en el LID, de aspecto inflamatorio. Resto sin cambios significativos.